TC de tórax
Descripción de hallazgos: Árbol traqueo-bronquial principal permeable. Pulmones sin imágenes de condensación ni nódulos sospechosos. No se observa derrame pleural ni pericárdico. Corazón de tamaño normal. Calcificaciones en arterias coronarias. Grandes vasos mediastínicos de calibre normales. Como variante anatómica se observa una arteria subclavia derecha aberrante. Linfonodos mediastínicos de tamaño normal. Linfonodos axilares derechos discretamente aumentados de tamaño. No se observa lesiones óseas traumáticas ni infiltrativas evidentes. Catéter yugular derecho con extremo en aurícula derecha.
Impresión: Ateromatosis coronaria.